Informe de TC de tórax
Descripción de hallazgos: Vía aérea central permeable. Parénquima pulmonar adecuadamente insuflados, sin imágenes de condensación, nódulos ni signos de enfermedad pulmonar intersticial. Diminutas imágenes calcificadas lineales periféricas en lóbulo inferior izquierdo de aspecto residual. Corazón y vasos mediastino de calibre y trayecto normal, no se evidencia de linfonodos mediastínicos mayores a 10 mm. Superficies de la pleura, pericardio sin alteraciones. No se demostró lesiones óseas destructivas.
Impresión diagnóstica: Sin evidencia de diseminación torácica.